Tomografía computada de tórax

Hallazgos:
Vía aérea principal permeable. Condensaciones y atelectasias que comprometen principalmente los segmentos superior del lóbulo inferior derecho, y ambos segmentos basales posteriores de ambos lóbulos inferiores. Además, se identifican opacidades nodulares con distribución con morfología de árbol en brote en lóbulo superior derecho. No se identifican nódulos pulmonares mayores de 4 mm. Principales vasos mediastínicos de trayecto y calibre conservado. Calcificaciones parietales en el arco aórtico y en arterias coronarias. Corazón de tamaño conservado, sin evidencias de derrame pericárdico. No se identifica linfonodos mediastínicos aumentados de tamaño. No se observa derrame pleural.

Impresión:
Condensaciones y atelectasias que comprometen parcialmente ambos lóbulos inferiores. Densidades nodulares con distribución en árbol en brote del lóbulo superior derecho, de aspecto inflamatorio-infeccioso de la vía aérea distal. Ateromatosis cálcica del arco aórtico y de arterias coronarias.